Informe de TC de tórax

Hallazgos:
Arbor traqueo bronquial principal permeable. Se compara con serie de tomografias computadas previas, apreciandose disminución de las densidades centrolobulillares focales de los lóbulos superiores y lóbulo medio, con persistencia solo de algunas tenues densidades asociadas a bronquiectasias subsegmentarias y bronquioloectasias aisladas sugerentes de impactación mucosa, Nódulo en vidrio esmerilado de 5 mm en el segmento lateral del lóbulo inferior izquierdo (imagen 111) sin cambios. No se observan imágenes de condensación, ni derrame pleural. Bandas atelectásicas basales bilaterales. Pericardio sin alteraciones. Corazón de tamaño normal. Grandes vasos mediastínicos de calibre y trayecto conservado. Nódulo poligonal del segmento medial del lóbulo medio, con aspecto de linfonodo, sin cambios. No se observan linfonodos mediastínicos aumentados de tamaño. No se observan lesiones traumáticas ni destructivas en el esqueleto torácico. IMPRESON TOMOGRAFICA: Pequeñas densidades centrolobulillares residuales, posiblemente por impactación mucosa, sin signos sugerentes de bronquiolitis infecciosa. Nódulo en vidrio esmerilado en el segmento basal lateral de lóbulo inferior izquierdo. Se sugiere controlar.